TC de tórax

ANTECEDENTES CLÍNICOS: No consignados en orden de examen. Se dispone de radiografías previas. TOBILLO IZQUIERDO: Osteopenia. Artrodesis tibio-talo-calcánea con clavo endomedular y tornillos de osteosíntesis, asociado a presencia de material denso en relación a los espacios articulares, que puede corresponder a cemento-injerto óseo. La superficie articular tibio-peroneo-astragalina se observa irregular, con erosiones y esclerosis subcondral, sin identificarse puentes óseos. Articulación subtalar media y posterior con signos de fusión parcial. Fractura del tercio distal de la tibia con segmentos bien alineados, y extensos puentes óseos. Área hipodensa de hasta 4 mm de espesor y 35 mm de longitud aproximadamente en relación al aspecto posterior del clavo endomedular, a nivel del tercio distal de la tibia asociada a pequeño rasgo de fractura alineado, con algunos puentes óseos reflejando signos de consolidación inicial. Área hipodensa de 10 mm de longitud y hasta 2,5 mm de espesor en relación al aspecto posterior del clavo endomedular a nivel del calcáneo, con bordes escleróticos. Subluxación hacia dorsal del hueso navicular, con espacio articular talo-navicular de amplitud disminuida, asociado a erosiones y leve esclerosis subcondral. Se observa disminución de volumen y fragmentación parcial del hueso navicular. Articulación calcáneo-cuboidea congruente, de amplitud disminuida, con fenómenos erosivos en relación a superficies articulares. Articulaciones cuneo-naviculares y tarso-metatarsianas congruentes, disminuidas de amplitud, con erosiones y discreta esclerosis subcondral. Subluxación dorsal de la segunda articulación metatarsofalángica. Fenómenos erosivos periarticulares de la 2ª a 5ª articulaciones metatarsofalángicas. Severa derrame articular en el tobillo. Edema de partes blandas en tobillo y mediopié. TOBILLO DERECHO: Osteopenia. No se identifican lesiones óseas traumáticas. Fragmentación completa del hueso navicular. Pérdida parcial de la congruencia de la articulación tibio-peroneo-astragalina, con subluxación hacia anterior del talo, asociado a disminución del espacio articular, esclerosis y fenómenos erosivos. Articulación tibio-peronea distal congruente, con extensos fenómenos erosivos en ambas superficies articulares, más extensos en el extremo distal del peroné. Severo derrame articular asociado. Articulación subtalar posterior congruente, de amplitud conservada. Articulación subtalar media medialmente subluxada, con diminución del espacio articular, y fenómenos erosivos de las superficies articulares. Articulación calcáneo-cuboidea de amplitud disminuida, con esclerosis y algunos fenómenos erosivos de las superficies articulares. Articulaciones tarso-metatarsianas, segunda a quinta articulaciones metatarsofalángicas y algunas interfalángicas disminuidas de amplitud, con esclerosis y erosiones. Edema de partes blandas del tobillo y mediopié.

Impresión:
Artrodesis tibio-talo-calcánea con signos de fusión parcial de articulaciones subtalar media y posterior. Signos sugerentes de aflojamiento del material de fijación izquierdo, asociados a fractura con signos de consolidación inicial en el tercio distal de la tibia. Signos de aflojamiento del material de artrodesis a nivel del calcáneo. Fractura periprotésica con signos de consolidación avanzada a nivel del tercio medio de la tibia. Artropatía de carácter inflamatoria de ambos tobillos y pies. Fragmentación de ambos hueso naviculares de mayor severidad en el lado izquierdo. Derrame articular en ambos tobillos.